Tomografía computada de tórax
Hallazgos: Tráquea y bronquios principales permeables, con algunas secreciones en bronquio fuente izquierdo. Banda parenquimatosa densa retráctil, con calcificaciones en la región apical del lóbulo superior izquierdo, de aspecto cicatricial. Severo enfisema centrolobulillar y paraseptal bilateral, de predominio en los lóbulos superiores, asociado a una bula apical derecha de 41 mm. Tenues opacidades reticulares periféricas en los lóbulos inferiores, asociadas a bronquiectasias y bronquiolectasias por tracción. Fibrosis periosteoficitaria en el lóbulo inferior derecho. No se observa panalización. No se observa condensación. Nódulos (2) de 4 mm en segmento anterior del lóbulo superior derecho. Opacidad nodular de 4 mm en segmento lingular inferior. Nódulo de 5 mm calcificado en el lóbulo superior izquierdo, benigno. Leve derrame pleural derecho. Corazón de tamaño normal. Pericardio sin alteraciones. Dilatación sacular focal en el arco aórtico, de 17 mm. Resto de los grandes vasos mediastínicos de calibre normal. El tronco de la arteria pulmonar mide 27 mm. Placas de ateroma calcificadas en aorta torácica, ramas supraaórticas y arterias coronarias. No se identifica linfonodos mediastínicos mayores de 10 mm. Moderada dilatación de la vía biliar intrahepática, mide hasta 12 mm, afinándose hacia distal. Nódulo hipodenso suprarrenal izquierdo, de 20 mm y 10 UH. No se observan lesiones óseas destructivas. Fracturas costales derechas de aspecto antiguo.
Impresión diagnóstica: Severo enfisema pulmonar asociado a elementos de fibrosis. Pequeños nódulos pulmonares bilaterales de naturaleza indeterminada. Leve derrame pleural derecho. Dilatación sacular de la aorta descendente. Ateroesclerosis aortocoronaria y de troncos supraaórticos. Nódulo suprarrenal izquierdo con caracteres de adenoma.